INFORME DE TC DE TÓRAX

DESCRIPCIÓN DE HALLAZGOS:
Examen técnicamente adecuado, con buena opacificación de la arteria pulmonar y sus ramas. De aspecto de llene endoluminal de la arteria para el segmento lateral del lóbulo inferior derecho, compatible con trombo de aspecto agudo. No se identifican otros defectos de llene. Tronco de la arteria pulmonar de 24 mm de diámetro. Cámaras cardiacas de tamaño conservado, con relación VD/VI < 1. Grandes vasos mediastínicos sin alteraciones. Dilatación de la arteria bronquial derecha, que mide 3 mm en su origen aórtico. Se observan 2 arterias bronquiales izquierdas, de diámetro límite alto, que miden 2 mm. Numerosas adenopatías mediastínicas, en posición subcarinal, paratraqueal superior e inferior derechas, paraaórticas y sub aórticas, la mayor tamaño paratraqueal inferior derecha de 18 mm. Derrame pleural bilateral de mayor cuantía a izquierda. Engrosamiento y discreto realce del pericardio asociado a derrame de leve cuantía. Árbol traqueo-bronquial principal permeable, con contenido adherido al tercio distal de la tráquea, que puede corresponder a secreciones. Múltiples nódulos pulmonares con densidad de partes blandas bilaterales, el de mayor tamaño mide 25 mm en el LSI. Foco de relleno alveolar - atelectasia del segmento anteromedial del lóbulo inferior izquierdo. Engrosamiento intersticial interlobulillar y axial principalmente en segmentos anteriores de ambos lóbulos superiores. Esqueleto torácico sin lesiones traumáticas ni infiltrativas evidentes. Lesiones hipodensas de aspecto quístico hepáticas, la mayor tamaño en lóbulo hepático derecho mide 15 mm. Número de adenopatías retrocrurales, del ligamento gastrohepático y del tronco celíaco.

IMPRESIÓN:
Tromboembolismo pulmonar agudo subsegmentario derecho, sin signos de sobrecarga ventricular. Nódulos pulmonares bilaterales de aspecto metastásico asociado a signos de linfangitis carcinomatosa. Foco de condensación-atelectasia del LII que puede tener un origen inflamatorio - infeccioso o neoplásico. Derrame pleural bilateral de mayor cuantía a izquierda. Derrame y engrosamiento pericárdico que puede tener un origen neoplásico. Adenopatías mediastínicas, retrocrurales, del ligamento gastrohepático y del tronco celíaco. Dilatación de la arteria bronquial derecha.